Descripción de hallazgos:
Tráquea y bronquios principales permeables. Se observan 5 nódulos pulmonares entre 2 y 4 mm en el LSD, uno de 3 mm en el segmento basal anterior del LID, uno de 4 mm en el LSI y tres de 3 mm en el LII. Linfonodo supraesternal de 8 mm, sin variaciones. Vasos mediastínicos de calibre conservado. Corazón de tamaño normal. No se observa derrame pleural ni pericárdico. Estructura ósea sin hallazgos significativos. Tiroidectomía.

Impresión:
Control de nódulos pulmonares, estables desde el año 2011.